Tomografía computada de tórax
Hallazgos: Árbol traqueo-bronquial principal permeable. Extensa panalización pulmonar de predominio periférico, asociada a bronquiectasias y bronquiolectasias por tracción, que compromete todos los lóbulos. Se acompaña de algunas opacidades en vidrio esmerilado de distribución parcheada hacia los lóbulos inferiores. Algunas imágenes quísticas pulmonares periféricas y engrosamientos pleuropulmonares en los lóbulos superiores. No se observa nódulos de aspecto sospechoso. Calcificaciones puntiformes pulmonares periféricas bilaterales. No se observa derrame pleural. Corazón de tamaño normal, pericardio fino. Grandes vasos mediastínicos de trayecto y calibre conservado. Tronco de la arteria pulmonar mide 27 mm en su eje transverso. Aorta ascendente mide 30 mm en el mismo plano. Linfonodos mediastínicos prevasculares, paratraqueales inferiores bilaterales y subcarinales aumentados de tamaño hasta 14 mm. No se observa lesiones óseas traumáticas ni infiltrativas.
Impresión diagnóstica: Enfermedad pulmonar difusa con fibrosis, con patrón consistente con UIP. Esto se acompaña con opacidades en vidrio esmerilado, que podría estar en contexto de exacerbación o de cuadro inflamatorio -infeccioso sobreagregado. Adenopatías mediastínicas.